TC DE TÓRAX
HALLAZGOS: Árbol traqueo-bronquial principal permeable. Campos pulmonares sin imágenes de condensación. Disminución de tamaño de los múltiples nódulos pulmonares sólidos bilaterales, a modo de ejemplo, uno del segmento basal posterior derecho, mide 15 mm (antes 21 mm, imagen 143) y a izquierda uno del segmento superior de LII, mide 9 mm (antes 15 mm, imagen 125). Superficies pleurales y pericardio sin alteraciones. Corazón de tamaño normal. Grandes vasos mediastínicos de trayecto y calibre normales. Disminución de tamaño de la adenopatía hiliar izquierda, actualmente de mide 6 mm en el eje corto, anteriormente media 13 mm. No se observa otros linfonodos mediastínicos aumentados de tamaño. Pequeña imagen esclerótica en el cuerpo vertebral de T9, inespecífica sin cambios. En el cuerpo vertebral de T12, existe una lesión focal hipodensa con esclerosis en sus bordes respecto a examen previo y que se asocia fractura de la plataforma superior de este cuerpo vertebral, con aspecto de un implante secundario.
IMPRESIÓN: Disminución significativa de tamaño de los nódulos pulmonares. Lesión focal del cuerpo vertebral de T12 con aspecto de un implante secundario.